TC DE TÓRAX
HALLAZGOS: Vía aérea principal permeable. Persisten algunos nódulos en vidrio esmerilado y pequeños focos de relleno alveolar mal definidos bilaterales, de predominio en lóbulos inferiores, que no han variado significativamente en cuantía o distribución. No han aparecido nuevos infiltrados pulmonares. Cambios aspecto secuelar en el ápice pulmonar izquierdo. No se observa derrame pleural. Estructuras del mediastino y esqueleto torácico sin variaciones.
IMPRESIÓN DIAGNÓSTICA: Compromiso pulmonar centrolobulillar bilateral de aspecto inflamatorio - infeccioso, sin cambios.